Informe de TC de tórax

Hallazgos:
Árbol traqueo-bronquial principal permeable, con acúmulo de secreciones a nivel del bronquio principal izquierdo. Bronquiectasias cilíndricas con algunas impactaciones mucosas en lóbulos inferiores. Pulmones adecuadamente insuflados con opacidades irregulares apicales, que impresionan cicatriciales y tenue retículo intralobulillar periférico en los lóbulos inferiores inespecífico de aspecto intersticial. Opacidad mixta periférica de 25 mm de diámetro en la cara posterior del lóbulo inferior derecho (imagen 232), con broncograma, sin cambios. Nódulo parcialmente calcificado en segmento ápico posterior del pulmón izquierdo de 75 mm. Corazón de tamaño normal, pericardio sin alteraciones. Grandes vasos mediastínicos de trayecto y calibre normales. Calcificaciones aisladas en aorta ascendente, cayado aórtico y origen de la arteria subclavia izquierda. No se observan linfonodos mediastínicos aumentados de tamaño. Esqueleto torácico sin lesiones traumáticas ni infiltrativas evidentes.

Impresión:
Opacidad focal mixta persistente en el lóbulo inferior derecho, sospechosa de lesión neoplásica pulmonar. Patología de la vía aérea caracterizada por bronquiectasias cilíndricas e impactación mucosa.